Descripción de hallazgos:
Árbol traqueo-bronquial principal permeable. No se identifica imágenes de condensación. Nódulo sólido 7 mm ubicado en el segmento basal lateral del lóbulo inferior derecho (serie 4, imagen 259). En la língula se reconoce nódulo sólido de morfología triangular de 8 mm, con aspecto de linfonodo intrapulmonar. (serie de 4, imagen 216) Atelectasias subsegmentarias bibasales, mayor izquierda. Superficies pleurales y pericardio sin alteraciones. Corazón de tamaño normal. Grandes vasos mediastínicos de trayecto y calibre normales. Escasas placas ateromatosas calcificadas aórticas. Adenopatìa subaórtica de 11 mm. Adenpatía hiliar derecha de 12mm. Linfonodos prominentes del hilio izquierdo y de ambas regiones axilares. Esqueleto torácico sin lesiones traumáticas ni infiltrativas evidentes.

Impresión:
Nódulo sólido en el segmento basal lateral del lóbulo inferior derecho, de carácter indeterminado. Nódulo sólido pulmonar lingular de morfología triangular, con aspecto de linfonodo intrapulmonar. Adenopatìa mediastínica e hiliar derecha.